Tomografía computada de tórax

Hallazgos:
Examen técnicamente adecuado, con buena opacificación de la arteria pulmonar y sus ramas. No se observan defectos de llene en el árbol arterial pulmonar compatibles con trombos. Tronco de la arteria pulmonar de 27 mm de diámetro. Cámaras cardiacas de tamaño conservado, con relación VD/VI < 1. Pericardio sin alteraciones. Aorta y vasos supraaórticos de calibre normal. Leve ateromatosis aórtica calcificada. No se observan linfonodos mediastínicos aumentados de tamaño. Leve derrame pleural izquierdo. Árbol traqueo-bronquial principal permeable. Pulmones adecuadamente insuflados, sin imágenes de condensación ni nódulos sospechosos. Opacidades lineales bibasales de aspecto atelectásico y atelectasias subsegmentarias pasivas basales izquierdas. Esqueleto torácico sin lesiones traumáticas ni destructivas. En los segmentos abdominales visibles se identifica moderado hidroneumoperitoneo..

Impresión diagnóstica:
Examen sin evidencias de tromboembolismo pulmonar. Atelectasias subsegmentarias bilaterales de predominio basal. Leve derrame pleural izquierdo. Leve ateromatosis cálcica aórtica.